Informe de TC de tórax
Antecedentes clínicos: Nódulo pulmonar derecho.
Hallazgos: Evidente vesical permeable. No se observan imágenes de condensación. Nódulo pulmonar sólido en segmento basal anterior del lóbulo inferior derecho de 6,5 mm medido por determinación semi automática 6 mm (imagen 238,), fusiforme. Se observan otros dos pequeños nódulos sólidos, en el lóbulo superior derecho (imagen 158) y en el segmento anterior del lóbulo inferior izquierdo (imagen 268) que miden 3,1 mm. Imagen cistoídea de 1 cm en lóbulo inferior derecho (imagen 207). Pericardio sin alteraciones.. No se observa derrame pleural. Grandes vasos mediastínicos de calibre y trayecto conservados. Corazón de tamaño normal. Calcificaciones en plano valvular aórtico. No se observan adenopatías mediastínicas. Pequeña calcificación en linfonodo hiliar derecho.. Esqueleto torácico sin lesiones de aspecto infiltrativo evidentes.
Impresión: Pequeños nódulos pulmonares de naturaleza indeterminada. Valvulopatía aórtica.